TC de tórax
Hallazgos: Árbol tráqueo-bronquial principal permeable. Grandes vasos mediastínicos de trayecto y calibre normal. Placa ateromatosa calcificada fina en arco aórtico. Pulmones bien insuflados, sin imágenes de condensación ni nódulos. No se observa derrame pleural. No se observa linfonodos mediastínicos aumentados de tamaño. Corazón de tamaño normal. Nódulo calcificado de 2mm en el segmento inferior de la língula. Pequeños defectos diafragmáticos posteriores bilaterales de hasta 32 mm a derecha, con mínima protrusión de tejido adiposo abdominal, compatible con hernias de Bochdalek
Impresión: Sin evidencia de compromiso torácica Nódulo calcificado benigno lingular Pequeñas hernias de Bochdalek bilateral, sin signos de complicación.